Tomografía computada de tórax

Descripción de hallazgos:
Árbol traqueo-bronquial principal permeable. Engrosamiento de paredes bronquiales. No se observa imágenes de condensación. Nódulo de base pleural de 6 mm en el segmento superior del lóbulo inferior derecho (imagen 157), de 4 mm en el segmento apical del lóbulo superior derecho (imagen 65), de 4 mm en el segmento ápico posterior del lóbulo superior izquierdo (imagen 65), de 5 mm en el segmento basal lateral del lóbulo inferior izquierdo (imagen 230), todos sin cambios respecto a estudio previo. Micronódulos y nódulos de distribución perilinfática en los lóbulos superiores, de predominio a derecha, estables. Escaso retículo intralobulillar en el segmento basal posterior y lateral del lóbulo inferior derecho y en el lóbulo medio. Focos de engrosamiento pleural apicales bilaterales y algunas calcificaciones pleurales basales izquierdas sin cambios. No se observa derrame pleural. Ateromatosis cálcica aórtica. Menor calibre de las venas yugular interna y subclavia derechas. Corazón de tamaño normal. Calcificaciones coronarias y valvular aórtica. Linfonodos paratraqueales inferiores derechos de hasta 10 mm. Linfonodo paracardíaco derecho de 6 mm. Linfonodos hiliares bilaterales aumentados de tamaño hasta 11 mm agrupados, que determinan disminución de calibre de las estructuras broncovasculares adyacentes. Lesiones óseas escleróticas del esqueleto torácico y costillas sin cambios. Reservorio de quimioterapia en pared torácica anterior izquierda con catéter con extremo en aurícula derecha.

Impresión diagnóstica:
Nódulos y micronódulos pulmonares bilaterales, de naturaleza indeterminada, sin cambios. Retículo intralobulillar en el lóbulo inferior derecho, que puede corresponder a fenómenos fibróticos iniciales. Adenopatías mediastínicas e hiliares bilaterales, sin cambios. Ateromatosis cálcica aortocoronaria. Lesiones óseas escleróticas del esqueleto torácico y costillas sin cambios.